TOMOGRAFÍA COMPUTADA DE TÓRAX

ANTECEDENTES CLÍNICOS:
CA de colon. Control.

HALLAZGOS:
Tráquea y bronquios permeables. Ascenso del hemidiafragma derecho y atelectasia pasiva del lóbulo inferior y lóbulo medio, sin cambios. Persisten pequeñas imágenes nodulares descritas previamente sin variaciones. No han aparecido nódulos sospechosos. No se observa derrame pleural. Aorta torácica y arteria pulmonar de calibre conservado. Corazón de tamaño normal. No se observan adenopatías hiliares o mediastínicas. Linfonodos cervicales inferiores y axilares normales. Persisten signos de obstrucción venosa central y circulación colateral por la pared torácica y el mediastino. Estructura ósea sin lesiones.

IMPRESIÓN:
Examen sin cambios al comparar con estudio previo.